Hallazgos:
Tráquea y bronquios principales permeables. Dilatación del tronco de la arteria pulmonar y ramas intrapulmonares. Drenaje venoso anómalo a vena cava superior de ramas del lóbulo superior derecho y aparentemente del lóbulo medio. Derrame pericárdico laminar. Cámaras cardíacas aumentadas de tamaño. Escasas densidades irregulares periféricas en ambos pulmonares, algunas asociadas a bronquiolectasias por tracción, como signos de fibrosis. Discreta distensión del esófago. No se observa derrame pleural.

Impresión:
Signos de hipertensión pulmonar. Signos incipientes de enfermedad pulmonar fibrosante. Drenaje venoso pulmonar anómalo parcial derecho.